INFORME DE TC DE TÓRAX

DESCRIPCIÓN DE HALLAZGOS:
Examen técnicamente adecuado, con buena opacificación de la arteria pulmonar y sus ramas. No se observan defectos de llene en las ramas de la arteria pulmonar compatibles con trombos. Tronco de la arteria pulmonar de 30 mm de diámetro. Cámaras cardiacas de tamaño conservado, con relación VD/VI < 1. Ateromatosis coronaria. Grandes vasos mediastínicos de trayecto normal. Ateromatosis calcificada aórtica. No se observan linfonodos mediastínicos aumentados de tamaño. Superficies pleurales y pericardio sin alteraciones. Tráquea y bronquios principales permeables, con secreciones mucosas. Opacidades reticulares subpleurales de predominio en lóbulos inferiores que puede corresponder a zona de hipoinsuflación. Enfisema paraseptal aislado. No se observa imágenes de condensación ni nódulos mayores de 6 mm. Esqueleto torácico sin lesiones traumáticas ni de aspecto residual. Cambios degenerativos en columna. Hernia hiatal.

IMPRESIÓN DIAGNÓSTICA:
Examen sin evidencia de tromboembolismo pulmonar. Aumento del calibre de la arteria pulmonar que puede estar en contexto de hipertensión pulmonar. Ateromatosis aórtica y coronaria.